Informe de TC de tórax
Hallazgos: Arbol tráqueo bronquial principal permeable. Pulmones adecuadamente insuflados, sin imágenes de condensación ni nodulos. Opacidades pulmonares posteiores bilaterales en vidrio esmerilado, de aspecto hipoventilatorio. Superficies pleurales y pericardio sin alteraciones. Minimo derrame pleural laminar derecho. Corazón de tamaño normal. Grandes vasos mediastinicos de trayecto y calibre normales. Como variante anatomica se aprecia el origen de la arteria vertebral izquierda en el arco aortico. No se observan linfonodos mediastínicos aumentados de tamaño. En torno al esofago distal hay imagenes serpinginosas sugerentes de varices. Vena acigos prominente. Esqueleto torácico sin lesiones. Edema subcutaneo.
Impresión: Minimo derrame pleural derecho. Varices esofagicas, vena acigos prominente.